Hallazgos:
Árbol traqueo-bronquial principal permeable. Pequeña traqueocele posterolateral derecho. No se identifican imágenes de condensación. Pequeño nódulo pulmonar de 3 mm en la língula (imagen 193). Atelectasias subsegmentarias bibasales, del lóbulo medio y língula. Superficies pleurales y pericardio sin alteraciones. Corazón de tamaño normal. Grandes vasos mediastínicos de trayecto y calibre normales. No se observan linfonodos mediastínicos aumentados de tamaño. Esqueleto torácico sin lesiones.

Impresión:
Pequeño nódulo pulmonar de la língula, de naturaleza indeterminada.